HALLAZGOS:
Árbol traqueo bronquial principal permeable. Obstrucción del bronquio fuente para el LID con atelectasia lobar completa y elevación del hemidiafragma ipsilateral. Cambios residuales del LSI. Foco de condensación en el segmento lateral del LM asociado a opacidades nodulares centrolobulillares y en árbol en brote adyacentes. Se identifican además, otras opacidades centrolobulillares, mal definidas asociadas a imágenes en árbol en brote de distribución periférica y peribroncovascular de predominio en ambos lóbulos superiores. No se observan nódulos de aspecto sospechoso. No se observa derrame pleural. Pericardio sin alteraciones. Corazón de tamaño normal. Grandes vasos mediastínicos de trayecto y calibre conservados. No se identifican linfonodos mediastínicos aumentados de tamaño. Esqueleto torácico sin lesiones traumáticas ni infiltrativas evidentes. Sobredistención vesicular sin cambios inflamatorios del tejido adiposo adyacente. Nefrolitiasis izquierda no obstructiva.

IMPRESIÓN:
Foco de condensación del LM y signos de bronquiolitis bilaterales asociado a densidades en árbol en brote que sugieren diseminación broncogéna. Considerar TBC en el diagnóstico diferencial. Obstrucción del bronquio fuente para el LID con atelectasia lobar completa. Sobredistención vesicular, inespecífica, puede estar en contexto de ayuno prolongado. Nefrolitiasis izquierda no obstructiva.